Tomografía computada de tórax

Antecedentes clínicos de neumonía por influenza. Insuficiencia cardíaca descompensada. Hallazgos. Tráquea y bronquios permeables, engrosamiento parietal bronquial difuso. Focos parcheados en vidrio esmerilado peribroncovascular y periférico en lóbulos superiores, lóbulos inferiores y lóbulo medio, confluentes, acompañados de algunos pequeños focos de condensación. No se identifica lesiones nodulares pulmonares de aspecto sospechoso. No hay evidencias de derrame pleural. Corazón de tamaño normal. Calcificación en anillo mitral. No hay evidencia de derrame pericárdico. Arteria pulmonar de calibre normal. Aorta de calibre normal, con pequeñas calcificaciones anterior del segmento tubular ascendente. No se identifica adenopatías en mediastino ni axilares. Secuela de mastectomía parcial izquierda. Calcificación gruesa mamaria derecha. No se identifica lesiones óseas destructivas. Focos enostósicos costales bilaterales aislados. Cambios degenerativos de la columna dorsal. Cerclajes esternales continuos. Estrecho contacto de la cuarta asa con el pericardio. Diminución difusa del coeficiente de atenuación hepático con caracteres de esteatosis

Impresión:
Vidrio esmerilado y rellene alveolar peribroncovascular bilateral, de inflamatorio - infeccioso. Ateromatosis aórtica. Esteatosis hepática difusa.